Tomografía computada de tórax
Hallazgos: Examen técnicamente adecuado, con buena opacificación de la arteria pulmonar y sus ramas. No se observan defectos de llene en el árbol arterial pulmonar compatibles con trombos. Tronco de la arteria pulmonar de calibre normal mide 20 mm de diámetro. Cámaras cardiacas de tamaño conservado, con relación VD/VI < 1. Ateromatosis cálcica aortica Grandes vasos mediastínicos de trayecto y calibre normal. No se observan linfonodos mediastínicos aumentados de tamaño. Superficies pleurales y pericardio sin alteraciones. Árbol traqueo-bronquial principal permeable. Pulmones adecuadamente insuflados, sin imágenes de condensación ni nódulos. Patrón de atenuacion en mosaico difuso bilateral con aparente disminución de tamaño de vasos en zonas más hipodensas. Esqueleto torácico sin lesiones. Aumento de tamaño del lóbulo tiroideo derecho asociado a imagen de aspecto quístico de 20 x 14 mm de diámetro. Se sugiere estudio diferido con ultrasonido. Incidentalmente se evidencian múltiples lesiones focales hepáticas de aspecto quístico y una lesión de similares características en el bazo
Impresión: Examen sin evidencias de tromboembolismo pulmonar. Patrón de atenuación de perfusión que puede estar en el contexto de enfermedad de via aérea pequeña Nodulo pulmonar en el lóbulo medio, inespecífico Lesión focal de aspecto quística esplénica.